TC de tórax
Hallazgos: Árbol tráqueo-bronquial principal permeable. Algunas secreciones traqueales. No se observan focos de condensación. Escasas opacidades nodulares centrolobulillares y pequeños focos en vidrio esmerilado en el segmento posterior del lóbulo superior derecho y en segmentos superior y basales anteromedial y lateral del lóbulo inferior izquierdo. Atelectasias subsegmentarias en el segmento basal anteromedial del lóbulo inferior izquierdo. Superficies pleurales y pericardio sin alteraciones. No se observa derrame pleural. Grandes vasos mediastínicos de trayecto y calibre normal. El tronco de la arteria pulmonar mide 28 mm. Ateromatosis cálcica aórtica y de los vasos supraaórticos. Calcificaciones parietales de la arteria mesentérica. Corazón de tamaño normal. Pericardio fino, sin derrame. No se observa linfonodos mediastínicos mayores de 10 mm. Leve disminución de altura de los cuerpos vertebrales T6, T7 y T8.
Impresión diagnóstica: Nódulos centrolobulillares y focos de vidrio esmerilado bilaterales, de posible origen inflamatorio - Infeccioso. Ateromatosis cálcica aórtica y de los vasos supraaórticos.